Informe de TC de tórax
Hallazgos: Vía aérea principal permeable. No se observa focos de condensación. Atelectasia parcial del lóbulo inferior izquierdo y atelectasias subsegmentarias en la língula. Derrame pleural izquierdo moderado con densidad de agua. Leve neumotórax izquierdo. Flap de disección en aorta torácica desde el arco aórtico hacia distal, hasta el nivel supradiafragmático, con extensión al segmento proximal de los tres troncos supraaórticos, que no ha variado significativamente respecto de tomografía previa. Los diámetros máximos de la aorta alcanzan los 49 mm a nivel del arco distal y en la aorta supradiafragmática. Leve cantidad de líquido con densidad de sangre adyacente a la aorta supra e infradiafragmática y escasas burbujas de gas, en relación a cambios postquirúrgicos de prótesis vascular. No se observa colecciones mediastínicas delimitadas. Tronco de la arteria pulmonar de calibre normal. Corazón de tamaño conservado. Prótesis valvular aórtica metálica y de la raíz aórtica/ aorta ascendente. No se observa derrame pericárdico. Linfonodos mediastínicos de tamaño normal. Esqueleto torácico sin lesiones infiltrativas. Alambres de esternotomía continuos. Fracturas desplazadas del sexto y séptimo arcos costales izquierdos, estabilizadas con asas de alambres que se encuentran continuos. También se observaba alambre estabilizando fractura de la unión costocondral del octavo arco a izquierda, asociado a pequeñas burbujas de gas y aumento de la densidad de las partes blandas adyacentes. Electrodos epicárdicos.
Impresión: Disección aórtica tipo B con extensión en troncos supraaórticos. Hidroneumotórax izquierdo. Cambios de aspecto postquirúrgico periaorta descendente. Fracturas costales izquierdas. Resto sin variaciones significativas.